HALLAZGOS: Examen técnicamente adecuado, con buena opacificación de la arteria pulmonar y sus ramas. No se observan defectos de llene en el árbol arterial pulmonar compatibles con trombos. Tronco de la arteria pulmonar de 31 mm de diámetro. Cámaras cardiacas de tamaño conservado, con relación VD/VI < 1. Restantes grandes vasos mediastínicos sin alteraciones. Ateromatosis mixta del arco aórtico. No se observan linfonodos mediastínicos aumentados de tamaño. Superficies pleurales y pericardio sin alteraciones. Árbol traqueo-bronquial principal permeable. Parénquima pulmonar con extensos focos en vidrio esmerilado de predominio periférico y basal, algunos de ellos con áreas de relleno alveolar. Asocia leve engrosamiento de los septos en bases. Esqueleto torácico sin lesiones agresivas.
IMPRESIÓN: Examen sin evidencias de tromboembolismo pulmonar. Hallazgos descritos en parénquima pulmonar son altamente sugerentes de neumonía por covid. Leve dilatación del tronco de la arteria pulmonar Ateromatosis mixta del arco aórtico.